Descripción de hallazgos: Raíz aórtica, unión sinotubular, arco aórtico, aorta descendente torácica y porción visible de la aorta abdominal de calibre y trayecto conservado, sin imágenes que sugieran disección, hematoma intramural ni Pseudoaneurismas. Normal emergencia de los troncos supraaórticos los que son de calibre y trayecto conservado. Algunas calcificaciones parietales aisladas en el cayado aórtico y en el tercio proximal de la subclavia izquierda. Arteria pulmonar de calibre y trayecto conservados. No se observa extravasación del medio de contraste hacia el mediastino así como neumomediastino. Tráquea y bronquios principales de calibre y trayecto conservados. Derrame pleural izquierdo leve con atelectasia-condensación de los segmentos posteriores del lóbulo inferior izquierdo. Pequeña área de vidrio esmerilado subpleural en relación al arco anterior de la quinta costilla izquierda sugerente de contusión pulmonar. Condensación con pérdida de volumen de los segmentos basales del lóbulo inferior derecho. No se observan laceraciones pulmonares. Fracturas costales izquierdas múltiples, con doble rasgo en arco posterior y anterior desde la primera a la cuarta costilla, estas dos últimas con cabalgamiento a nivel del arco posterior. Fracturas costales no desplazadas del arco posterior de las costillas quinta a novena. No se observan adenopatías mediastínicas. Corazón de tamaño normal, sin evidencias de derrame pericárdico. Los cortes de abdomen no demuestran alteraciones significativas, en especial no se observan laceraciones esplénicas ni hepáticas.
Impresión diagnóstica: Fracturas costales múltiples del hemitórax izquierdo. Tórax volante de la primera a la cuarta costillas. Leve derrame pleural izquierdo. Condensación y atelectasia en ambos lóbulos inferiores.